INFORME DE TC DE TÓRAX

DESCRIPCIÓN DE HALLAZGOS:
Recambio por prótesis mecánica sin alteraciones en el anillo valvular. Recambio de aorta ascendente, con material hipodenso rodeando al lumen permeable, que permanece de similar espesor que en estudio previo, mostrando una ulceración hacía anterior, la que no ha variado , impresiona como hematoma crónico organizado entre el tubo protésico y la pared aórtica nativa. El aspecto lateral izquierdo de estre hematoma impronta al tronco de arteria pulmonar, aunque ya no se observa la imagen móvil intraluminal que era visibles en estudio previo, lo que plantea que correspondía a trombosis in situ. El tronco de arteria pulmonar se observa permeable al igual que las ramas principales. El arco aórtico presenta extensa disección residual con sitio de entrada primario proximal y extensión al origen de la de innominada y carótida izquierda, con buen flujo hacia distal en estos vasos. Disección se extiende al segmento ilíaco externo bilateral, con falso lumen completamente permeable, sin signos de compresión del lumen verdadero ni dilatación significativa del segmento comprometido en este intervalo de tiempo. No hay signos de malperfusion visceral. La vía aérea central es permeable, en el tórax persiste múltiples nódulos pulmonares espiculados neoplásicos que han aumentado de tamaño, a modo de ejemplo un nódulo del lóbulo superior izquierdo mide 20 mm versus 17 mm estudio previo (imagen 70). No hay derrame pleural ni pericárdico.

IMPRESIÓN:
Hematoma cronico organizado rodeando la protesis de la aorta ascendente, que ha permanecido estable en tamaño, e impronta el tronco de arteria pulmonar, a este nivel se ha resuelto una imagen lineal móvil intraluminal, lo que sugiere que se trataba de trombosis in situ. Ulcera anterior en relación a la aorta ascendente, que permanecen estable. Disección residual del arco y aorta descendente toracoabdominal, sin variación. Enfermedad neoplásica diseminada, numerosos nódulos pulmonares metastásicos, que han aumentado de tamaño.